INFORME DE TC DE TÓRAX
HALLAZGOS: Examen técnicamente adecuado, con buena opacificación de la arteria pulmonar y sus ramas. No se observan defectos de llene en el árbol arterial pulmonar compatibles con trombos. Tronco de la arteria pulmonar de 24 mm de diámetro. Cámaras cardiacas de tamaño conservado, con relación VD/VI < 1. Grandes vasos mediastínicos sin alteraciones. Placas de ateroma mixtas parcialmente calcificadas en el arco aórtico y aorta descendente. Adenopatía hiliar derecha de 10 mm de eje menor. Superficies pleurales y pericardio sin alteraciones. Árbol traqueo-bronquial principal permeable. Escasas secreciones en tráquea y tapones mucosos en bronquios segmentarios basales derecho. No se observan imágenes de condensación. Pequeños nódulos centrolobulillares en base izquierda, algunos con disposición de árbol en brote. Atelectasias subsegmentarias en língula y segmentos basales del lóbulo inferior izquierdo. Fractura por aplastamiento del cuerpo vertebral T11.
IMPRESIÓN: Examen sin evidencias de tromboembolismo pulmonar. Signos de bronquiolitis infecciosa. Fractura por aplastamiento del cuerpo vertebral T11. Ateromatosis aórtica.